INFORME DE TC DE TÓRAX

HALLAZGOS:
Árbol tráqueo bronquial principal permeable, con algunas secreciones en bronquio fuente izquierdo. Ascenso del hemidiafragma izquierdo. No se observan imágenes de condensación. Engrosamiento intersticial axial del LII. Fenómenos atelectásicos de los segmentos basales del lóbulo inferior izquierdo y língula. Tenues opacidades en vidrio esmerilado de distribución en parche pulmonares bilaterales. Derrame pleural laminar izquierdo. No se observa neumotórax. Nódulo pulmonar sólido de 7 mm en el segmento superior del LII. Pleura y pericardio sin alteraciones. Linfonodos paratraqueal inferior izquierdo de 11 mm, supraclavicular izquierdo de 22 mm e hiliares izquierdos de 7 mm. Sonda enteral con extremo infra diafragmático. Grandes vasos mediastínicos de calibre normal. La aorta ascendente mide 32 mm y el tronco de la arteria pulmonar 26 mm. Corazón de tamaño normal. Calcificaciones en arterias coronarias. Fracturas costales izquierdas de aspecto antiguo y disminución de altura del cuerpo vertebral C7.

IMPRESIÓN DIAGNÓSTICA:
Nódulo pulmonar izquierdo, de carácter inespecífico. Adenopatías supraclaviculares, mediastínicas e hiliares izquierdas. Atelectasia basal izquierda. Ateromatosis coronaria.